TOMOGRAFÍA COMPUTADA DE TÓRAX

DESCRIPCIÓN DE HALLAZGOS:
Árbol tráqueo-bronquial principal permeable. Pulmones bien insuflados, sin imágenes de condensación. Nódulo sólido de 4 mm en el segmento superior del LID (imagen 79). Pequeño nódulo de 3 mm en el segmento anterior de lóbulo superior derecho (imagen 55). No se observa derrame pleural. No se observa linfonodos mediastínicos aumentados de tamaño. Corazón de tamaño normal. Grandes vasos mediastínicos de trayecto y calibre normal. Placas de ateroma calcificadas aórticas y en las coronarias. Esqueleto óseo sin lesiones destructivas. Cambios degenerativos de la columna dorsal. Disminución de volumen, retracción y algunas calcificaciones en relación al tejido mamario derecho.

IMPRESIÓN:
Pequeños nódulos pulmonares derechos de naturaleza indeterminada. Ateromatosis aórtica y coronaria.